TC de tórax

Descripción de hallazgos:
Se obtiene contraste adecuado de arteria pulmonar y sus ramas hasta nivel segmentario. No se observa defecto de llene sugerente de trombo. Tronco de la arteria pulmonar de calibre normal. Cámaras cardíaca de tamaño normal. Relación VD /VI menor a 1. Pericardio fino. Tráquea y bronquios principales permeables. No se observa foco de condensación pulmonar. Placa calcificada en el arco aórtico.

Impresión diagnóstica:
Sin evidencia de tromboembolía pulmonar